Tomografía computada de tórax

Hallazgos:
Árbol traqueo-bronquial principal permeable. Pulmones sin imágenes de condensación. Aumento de tamaño del nódulo sólido del segmento medial del LM (imagen 214), mide 10 mm, previamente 4 mm. Nódulo en vidrio esmerilado de 4mm en el segmento apico-posterior del LSI (imagen 129), sin cambios. No han aparecido nuevos nódulos. No han aparecido otros nódulos. Superficies pleurales y pericardio sin alteraciones. Corazón de tamaño normal. Calcificaciones coronarias. Grandes vasos mediastínicos de trayecto y calibre normales. No se observan linfonodos mediastínicos ni axilares aumentados de tamaño. Esqueleto torácico sin lesiones infiltrativas ni traumáticas evidentes. Reservorio de quimioterapia en región pectoral derecha con extremo del catéter en vena cava superior.

Impresión:
Aumento significativo de tamaño del nódulo pulmonar derecho, sugerente de implante secundario. Resto del estudio sin cambios.